Informe de TC de tórax

Hallazgos:
Vía aérea principal permeable. Focos de vidrio esmerilado bilaterales, algunos de morfología redondeada, que comprometen todos los lóbulos pulmonares, con predominio en las regiones basales. Se identifica además en los segmentos basales del lóbulo inferior derecho opacidades reticulares, bronquiectasias y bronquiolectasias por tracción, que determinan leve disminución de su volumen. No se observa derrame pleural ni neumotórax. Dilatación del tronco de la arteria pulmonar, mide 39 mm. Restantes grandes vasos mediastínicos de calibre normal. Corazón de tamaño normal. No se identifica derrame pericárdico. Adenopatía paracardíaca derecha de 11 mm. No se aprecian lesiones óseas traumáticas ni destructivas. Esteatosis hepática. Colecistolitiasis.

Impresión:
Neumonía multifocal, con patrón altamente sugerente de COVID-19. Signos de enfermedad pulmonar intersticial fibrosante en el lóbulo inferior derecho. Dilatación del tronco de la arteria pulmonar, inespecífico. Adenopatía paracardíaca derecha. Esteatosis hepática. Colecistolitiasis.